Tomografía computada de tórax
Hallazgos: Árbol traqueo-bronquial principal permeable. El nódulo mixto del segmento apical del lóbulo superior derecho ha aumentado de tamaño, de 6 a 10 mm, y también muestra mayor componente sólido. (Imagen 73). Han aparecido numerosos pequeños nódulos pulmonares de entre 2 y 7 mm, p.ej. en lóbulo superior, lóbulo medio y lóbulo inferior derechos (imágenes 110, 125, 129, 134, 137, 179, 184, 217) y también en pulmón izquierdo (p.ej. imágenes 79, 206 y 224). Algunas pequeñas imágenes micronodulares peribronquiales agrupadas periféricas p.ej. en región apical del lóbulo superior derecho, adyacentes a la cisura mayor derecha y en segmento basal posterior del lóbulo inferior derecho, que pueden ser de origen inflamatorio. No se aprecia focos de condensación. Persiste un foco de vidrio esmerilado difuso adyacente a la cisura mayor derecha (imagen 179), que no ha variado. El resto de los de los focos de vidrio difuso se han resuelto. Atelectasias subsegmentarias bilaterales. Pleura y pericardio sin alteraciones. Corazón de tamaño normal. Grandes vasos mediastínicos de calibre conservado. Placas parietales aórticas calcificadas. Adenopatías retrocrurales de hasta 12 mm. Resto de linfonodos mediastínicos menores de 10 mm. Lesiones escleróticas bien definidas, de bordes espiculados y con densidad mayor a 1200 UH en los cuerpos vertebrales de L2 y L3 , que han si bien pueden corresponder a focos de enostosis, no eran visibles en estudio previo de 2017. Cambios postquirúrgicos de gastrectomía, con sutura término-terminal ascendida al tórax.
Impresión: Aumento de tamaño y del componente sólido del nódulo mixto apical derecho, de aspecto sospechoso y que podría corresponder a neoplasia primaria. Han aparecido pequeños nódulos pulmonares bilaterales, de naturaleza indeterminada. Adenopatías retrocrurales, indeterminadas. Ateromatosis aórtica.